Informe de TC de tórax

Descripción de hallazgos:
Examen técnicamente adecuado, con buena opacificación de la arteria pulmonar y sus ramas. No se observa defectos de llene en el árbol arterial pulmonar compatibles con trombos. Grandes vasos mediastínicos sin alteraciones. El tronco de la arteria pulmonar mide 26 mm de diámetro. Cámaras cardiacas de tamaño conservado, con relación VD/VI < 1. Ateromatosis aórtica y coronaria. Árbol traqueo-bronquial principal permeable. Han aparecido focos de condensación de gran parte de los lóbulos inferiores, especialmente del derecho y, en menor medida, del lóbulo medio. Focos periféricos de relleno alveolar en los lóbulos superiores. Derrame pleural laminar izquierdo. Adenopatías mediastínicas paratraqueales inferiores derechas, hiliares bilaterales y retrocrurales izquierdas de mayor tamaño que en estudio previo. Esqueleto torácico sin lesiones traumáticas ni infiltrativas evidentes.

Impresión:
Examen sin evidencias de tromboembolismo pulmonar. Focos de condensación bilaterales, compatibles con neumonía. Adenopatías mediastínicas de mayor tamaño que en estudio previo. Ateromatosis aorto-coronaria.